INFORME DE TC DE TÓRAX
HALLAZGOS: Se logra adecuado contraste a nivel de arteria pulmonar y ramas segmentarias. No se observan defectos de llene sugerentes de trombos. Arteria pulmonar a nivel de la bifurcación de calibre normal. Grandes vasos mediastínicos de trayecto y calibre conservados. Cámaras cardiacas de tamaño normal, sin desviación de septo y con relación VD/VI menor a 1. Leve neumotórax derecho. Árbol tráqueo-bronquial principal permeable. Leve derrame pleural derecho con componente intracisural. Extenso derrame pleural izquierdo, con condensación y atelectasia del lóbulo inferior. Enfisema paraseptal apical bilateral. No se observa linfonodos mediastínicos aumentados de tamaño. Higado de contorno irregular, disminuido de tamaño, con prominencia del lóbulo izquierdo. Esplenomegalia. Moderada ascitis. Sonda nasoenteral, con extremo distal caudal a estomago.
IMPRESIÓN: Examen negativo para tromboembolismo pulmonar. Neumotórax derecho. Derrame pleural bilateral, mayor a izquierda. Signos de daño hepático crónico. Moderada ascitis.